INFORME DE TC DE TÓRAX

HALLAZGOS:
Árbol tráqueo-bronquial principal permeable. Bronquiectasias cilíndricas en lóbulo superior derecho y lóbulo medio. Grandes vasos mediastínicos de trayecto y calibre normal. Placas de ateroma calcificadas marginales en aorta. Pulmones bien insuflados, sin imágenes de condensación. Nódulos sólidos de 3 mm en el segmento lingular (imagen 79) y en el segmento lateral del LII (imagen 87), sin cambios. Banda atelectásica basal izquierda. Pequeña hernia de Bochdalek izquierda. No se observa derrame pleural. No se observan linfonodos mediastínicos mayores de 10 mm. Corazón de tamaño normal.

IMPRESIÓN DIAGNÓSTICA:
Control ca colon. Pequeños nódulos pulmonares de naturaleza indeterminada, estables.